DESCRIPCIÓN DE HALLAZGOS: Árbol traqueo bronquial principal permeable. No se observan focos de condensación. El nódulo descrito en el segmento basal lateral del LID mide actualmente 2-3 mm (imagen 223), sin halo en vidrio esmerilado. Otro pequeño nódulo de 3 mm (imagen 268) segmento basal posterior del LID, sin cambios. Pequeño nódulo subpleural de 4 mm en el lóbulo inferior izquierdo, sin cambios. Se identifica un nódulo sólido lobulado en el segmento basal lateral del LID (imagen 242) de 8 mm, que no estaba presente en el examen previo. Superficie pleural sin alteraciones. Corazón de tamaño normal. No se observa derrame pericárdico. Grandes vasos mediastínicos de calibre y trayecto normales. Placas de ateroma calcificadas aórticas, coronarias y de vasos supraaórticos. No se observan linfonodos mediastínicos aumentados de tamaño. Esqueleto torácico sin lesiones traumáticas ni infiltrativas evidentes.
IMPRESIÓN DIAGNÓSTICA: Nódulo pulmonar basal derecho sin cambios al comparar con estudio anterior. Aparición de un nódulo de 8 mm en el lóbulo inferior derecho, de naturaleza indeterminada. Ateromatosis aórtica y de arterias coronarias. Se sugiere control.